Hallazgos:
Vía aérea principal permeable. No se observa focos de condensación ni nódulos pulmonares de carácter sospechoso. Persiste de similar extensión enfermedad pulmonar difusa fibrosante de predominio basal, con retículo periférico y bronquiectasias y bronquiolectasias por tracción, sin panalización. Leve enfisema pulmonar paraseptal. No se observa derrame pleural. Grandes vasos mediastínicos permeables y de calibre normal. Escasas placas de ateroma calcificadas parietales aórticas. Leve dilatación de arterias bronquiales hasta 2,7 mm. Corazón de tamaño normal. No se observa derrame pericárdico. Calcificaciones coronarias. Glándula tiroides heterogénea, con algunos nódulos hipodensos bilaterales. No se observa adenopatías mediastínicas. Esqueleto torácico sin lesiones destructivas.

Impresión:
Enfermedad pulmonar difusa fibrosante, estable, posiblemente NSIP fibrosa en contexto de enfermedad de base. Ateromatosis aortocoronaria.